HALLAZGOS: Árbol traqueobronquial principal permeable. Atelectasias subsegmentarias en segmentos medial del lóbulo medio, lingular superior y lóbulos inferiores. No se observa imágenes de condensación ni nódulos pulmonares mayores de 4 mm. Superficies pleurales sin alteraciones. No se observa derrame pleural. Corazón de tamaño normal. Grandes vasos mediastínicos de trayecto y calibre conservados. Ateromatosis cálcica aortocoronaria. No se observa linfonodos mediastínicos aumentados de tamaño. Esqueleto torácico sin alteraciones infiltrativas ni expansivas evidentes.
IMPRESIÓN: Ateromatosis aortocoronaria.